TC DE TÓRAX

ANTECEDENTES CLÍNICOS:
Disnea en estudio, mieloma múltiple, enfermedad renal crónica. Se dispone de tomografía computada del 8 de junio del 2018 para comparar.

HALLAZGOS:
Tráquea y bronquios principales permeables. Leve engrosamiento de las paredes bronquiales y bronquiectasias cilíndricas en los lóbulos inferiores. Se han resuelto los focos de condensación de los lóbulos inferiores casi completamente, persistiendo un pequeño foco en el segmento basal posterior del lóbulo inferior derecho Bandas atelectásicas bibasales. Persiste nódulo pulmonar en vidrio esmerilado en el segmento anterior del lóbulo superior derecho de aproximadamente 12 mm, sin cambios significativos (imagen 137). No hay evidencias de derrame pleural. Corazón con leve hipertrofia ventricular izquierda. Arteria pulmonar de calibre normal. Aorta de calibre y trayecto normal, elongada, Catéter venoso de quimioterapia subclavio izquierdo con extremo distal en vena cava superior. No se identifican adenopatías mediastínicas ni axilares. Persiste compromiso osteolítico difuso, con fracturas antiguas costales, vertebrales y del cuerpo del esternón, algunas lesiones costales presentan componente de partes blandas asociado, similar a examen previo. Cemento de cuerpos vertebrales dorsales medios.

IMPRESIÓN:
Resolución casi completa de los focos de condensación de los lóbulos inferiores. Nódulo en vidrio esmerilado persistente en el lóbulo superior derecho, sin cambios. Bronquiectasias bilaterales. Compromiso óseo lítico difuso según lo descrito, en contexto de enfermedad de base, estable.